TC DE TÓRAX
HALLAZGOS: Extensa masa sólida pulmonar derecha, centrada en el hilio hacia superior, con extensión a mediastino anterior medio y superior, que estenosa la porción distal de la tráquea, bronquio principal derecho y oblitera el bronquio para el segmento superior del lóbulo superior derecho. La masa también oblitera la arteria pulmonar para el segmento superior del lóbulo superior derecho y contacta ampliamente sin plano de clivaje la vena cava superior y el tronco braquiocefálico derecho, los cuales impresionan permeables. Múltiples otros nódulos ovalados rodean la lesión principal presentando también nódulos sólidos en los planos cisurales a derecha y superficie pleural del segmento superior del lóbulo inferior derecho. A izquierda en el segmento superior del lóbulo inferior izquierdo se visualiza nódulo cavitado de 24 mm. Escaso enfisema paraseptal a derecha. No identifico focos de condensación. No identifico derrame pleural ni pericárdico. Corazón de tamaño normal. Ateromatosis aortocoronaria. Adenopatías mediastínicas,de hasta 12 mm, prevasculares, paratraqueales inferiores izquierdas, subcarinales y algunas adenopatías cervicales inferiores derechas. Esqueleto torácico sin lesiones de aspecto agresivo. Fractura antigua humeral derecha.
IMPRESIÓN: Masa pulmonar derecha de aspecto neoplásico con invasión mediastínica y compromiso nodular bilateral con las características descritas. Adenopatías mediastínicas y cervicales inferiores derechas, de aspecto metastásicas. Enfisema pulmonar. Ateromatosis aortocoronaria.